Hallazgos:
Árbol traqueo-bronquial principal permeable. Algunas secreciones traqueales. Bronquiectasias cilíndricas en el segmento apical del lóbulo inferior derehco. Atelectasias subsegmentarias de ambos segmentos posteriores de los lóbulos inferiores. No se demostró nódulos pulmonares mayores de 4 mm. Dos imágenes cistoídeas de hasta 7 mm basales izquierdas. No se observa neumotórax. Superficie pleural y pericardio sin alteraciones. Corazón aumentado de tamaño en forma global. Extensa ateromatosis calcificada de vasos coronarios. Calcificación del anillo valvular mitral y aórtico. Tronco de la arteria pulmonar aumentado de calibre, mide 38 mm de diámetro. Aorta ascendente mide 39 mm. Resto de vasos mediastínicos de calibre y trayecto conservados. Ateromatosis calcificada aórtica y de vasos supraaórticos. No se observa linfonodos mediastínicos aumentados de tamaño. Secuelas de fractura de 7 a 10° arcos costales posteriores izquierdos. No se observa lesiones infiltrativas evidentes. Catéter venoso yugular derecho, con extremo distal en vena cava superior.

Impresión:
Examen sin evidencia de neumotórax. Aumento de calibre del tronco de la arteria pulmonar, sugerente de hipertensión pulmonar. Pequeños nódulos pulmonares, inespecíficos. Cardiomegalia. Bronquiectasias basales derechas. Ateromatosis aortocoronaria.